Hallazgos: Árbol traqueo-bronquial principal permeable. Cambios cicatriciales de lobectomía inferior derecha. Clips quirúrgicos en mediastino e hilio a derecha. Pericardio sin alteraciones. Corazón de tamaño normal. Grandes vasos mediastínicos de trayecto y calibre normales. No se observan linfonodos mediastínicos mayores de 10 mm. Reservorio pectoral izquierdo con extremo distal en vena cava superior. Esqueleto torácico sin lesiones traumáticas ni infiltrativas evidentes.
Impresión: Examen sin signos de recidiva o diseminación de su primario conocido.